TC de tórax
Hallazgos: Vía aérea principal permeable. No se observa focos de condensación ni nódulos sospechosos. Superficies pleurales y pericardio sin alteraciones. Corazón de tamaño normal. Grandes vasos mediastínicos de trayecto y calibre normales. Ateromatosis cálcica aortocoronaria. No se observan adenopatías mediastínicas. La adenopatía supraclavicular izquierda ha disminuido levemente de tamaño, actualmente mide 8 mm. Esqueleto torácico sin lesiones traumáticas ni infiltrativas evidentes.
Impresión: Adenopatía supraclavicular izquierda de menor tamaño que en estudio previo. Ateromatosis cálcica aorto-coronaria.